Informe de TC de tórax
Hallazgos: Vía aérea principal permeable. Tubo traqueal con extremo a 28 mm. de la carina. Opacidades pulmonares apicales derechas de aspecto cicatricial, sin cambios. El derrame pleural bilateral ha aumentado significativamente a derecha, con algunos contornos convexos, es de baja densidad. Leve neumotórax izquierdo. Tubo de drenaje ubicado en la región póstero superior del espacio pleural izquierdo. Algunos nódulos pulmonares bilaterales, el mayor en segmento basal anterior del LID, sin cambios significativos. Enfisema centroacinar bilateral. Fenómenos atelectásicos en los lóbulos inferiores. Grandes vasos mediastínicos de trayecto conservado. Calcificaciones parietales aórticas. Catéter central izquierdo con extremo en vena cava superior. Corazón de tamaño normal. Leve cantidad de líquido pericárdico. Aumento de densidad del tejido adiposo del mediastino anterior, con algunas burbujas. Linfonodos mediastínicos de tamaño conservado. Sonda enteral con extremo infradiafragmático. Enfisema de las partes blandas de la pared toraco abdominal izquierda y región cervical. Fracturas costales izquierdas de aspecto antiguo.
Impresión: Derrame pleural bilateral, a derecha de mayor cuantía que en estudio previo, con algunos signos de complicación. Neumotórax izquierdo leve. Enfisema pulmonar. Pequeños nódulos pulmonares bilaterales y cambios cicatriciales apicales derechos sin variaciones. Aumento de densidad del tejido adiposo mediastínico, posiblemente edema.